Hallazgos:
Árbol traqueobronquial permeable. Leve engrosamiento bronquial difuso. Pulmones sin focos de condensación ni nódulos de aspecto sospechoso. Opacidad nodular de morfología triangular en segmento anterior del lóbulo superior derecho de 4 mm (imagen 150), que puede corresponder a un linfonodo intrapulmonar y dos nódulos calcificados derechos menores de 3 mm, benignos. Leve enfisema paraseptal y trazas de centroacinar, de predominio en lóbulos superiores. Superficies pleurales y pericardio sin alteraciones. Corazón de tamaño normal. Grandes vasos mediastínicos de calibre y trayecto normal. No se observan linfonodos mediastínicos aumentados de tamaño. Linfonodo axilar derecho prominente con hilio graso conservado, mide 12 mm en su eje axial menor. Esqueleto torácico sin lesiones de aspecto agresivo. Lesión hipodensa más definida en este estudio no contrastado, de aproximadamente 40 mm en los segmentos posteriores del lóbulo hepático derecho.

Impresión:
Leve enfisema pulmonar. Adenopatía axilar derecha, inespecífica. Lesión focal hepática no caracterizable en este estudio. De estimarse necesario considerar evaluar con TAC o RM de abdomen y pelvis con contraste (trifásico).